TC DE TÓRAX

HALLAZGOS:
Vía aérea principal permeable con pequeño divertículo traqueal. Engrosamiento difuso de las paredes bronquiales. Persiste condensación del lóbulo inferior izquierdo, de leve mayor cuantía. Ha aparecido un pequeño foco de relleno alveolar periférico en segmento basal posterior del lóbulo inferior derecho. Disminución de las opacidades centrolobulillares difusas bilaterales, descritas en examen anterior. Pequeñas áreas de vidrio esmerilado en parche, peribroncovasculares, que predominan en el segmento apicoposterior del lóbulo superior izquierdo, de significativo menor tamaño que en estudios previos. Nódulo pulmonar sólido de 5 mm en segmento medial del lóbulo medio (imagen 83). No se observa derrame pleural. Corazón de tamaño normal. Pericardio sin alteraciones. Grandes vasos mediastínicos e hiliares de calibre y trayecto conservado. Múltiples linfonodos mediastínicos, el de mayor tamaño prevascular que mide10 mm y linfonodo hiliar izquierdo de 9 mm, de leve menor tamaño. Sonda enteral con extremo distal en estómago. Esqueleto torácico sin evidencias de lesiones traumáticas ni infiltrativas evidentes. Leve espondilosis dorsal.

IMPRESIÓN:
Condensación basal izquierda de mayor cuantía con respecto a examen previo y aparición de pequeño foco de relleno alveolar basal derecho. Vidrio esmerilado y bronquiolitis difusa bilateral en resolución. Nódulo pulmonar del lóbulo medio de naturaleza indeterminada, sin cambios.